INFORME DE TC DE TÓRAX

DESCRIPCIÓN DE HALLAZGOS:
Tráquea y bronquios de calibre normal, permeables. No se observan nódulos pulmonares sospechosos. Corazón de tamaño normal. Pericardio fino. Arteria pulmonar de calibre conservado. Aorta de calibre y trayecto normales. Vena cava superior y tronco vasculares supraaórticos de calibres conservados. Catéter venoso subclavio izquierdo con extremo distal en vena cava superior.

IMPRESIÓN:
Control Ca testicular. Examen sin evidencia compromiso metastásico por su enfermedad.